Tomografía computada de tórax
Hallazgos: Árbol tráqueo-bronquial principal permeable. No se observa focos de condensación. Los nódulos pulmonares sólidos en el segmento basal posterior del lóbulo inferior derecho y el segmento anterior del lóbulo superior izquierdo persisten de similar tamaño. No han aparecido nuevos nódulos de aspecto sospechoso. Imagen quística aislada de 4 mm en el segmento basal posterior del lóbulo inferior derecho sin cambios. Corazón de tamaño normal. No se observa engrosamiento ni derrame pericardico. Disminución del calibre de la vena yugular derecha asociado a presencia de catéter de reservorio pectoral derecho, cuyo extremo distal se encuentra en aurícula derecha. Resto de grandes vasos mediastínicos de calibre y trayecto conservado. No se observa engrosamiento ni derrame pleural. No se observan linfonodos mediastínicos ni hiliares aumentados de tamaño. Esqueleto torácico sin lesiones óseas destructivas.
Impresión: Nódulos pulmonares bilaterales sin cambios respecto al estudio previo. Disminución de calibre de la vena yugular derecha.